INFORME DE TC DE TÓRAX
DESCRIPCIÓN DE HALLAZGOS: Árbol tráqueo-bronquial principal permeable. Grandes vasos mediastínicos de trayecto normal. Aorta levemente dilatada hasta 41 mm de diámetro con extenso compromiso ateromatoso. Placas calcificadas a nivel de anillo valvular aórtico, arterias coronarias, arco, vasos supraórticos, aorta torácica descendente y abdominal. Tronco arteria pulmonar de 30 mm de diametro. No se observan defectos de llene. En el parénquima pulmonar se observa un patrón de reticulado intralobulillar bilateral difuso de predominio basal y periférico asociado a bronquiectasias y bronquiolectasias por tracción y algunos septos engrosados, elementos sugerentes de fibrosis, sin evidencias de panalización. En el lóbulo superior e inferior derecho se observa opacidades focales en vidrio esmerilado. Nódulo pulmonar sólido en segmento anterior del LSD de 5 mm. Leve derramen pleural izquierdo, que ocupa la cisura mayor. Linfonodo paratraqueal derecho aumentado de tamaño hasta 12 mm. Corazón aumentado de tamaño, de predominio cavidades izquierdas. Adelgazamiento de la pared del septo Múltiples fracturas costales antiguas. Nódulo tiroideo izquierdo de 16x10mm. Lesiones quísticas simples renales bilaterales.
IMPRESIÓN: Enfermedad pulmonar difusa con elementos de fibrosis sin panal como elemento predominante, por lo que puede corresponder a UIP atípica o NSIP fibrosa. Las areas en vidrio esmerilado focales, pueden indicar un cuadro agudo sobreagregado ¿infección? ¿exacerbación de su enfermedad pulmonar? Nódulo pulmonar de naturaleza indeterminada. Leve derrame pleural izquierdo.